Tomografía computada de tórax

Descripción de hallazgos:
Artefacto de movimiento. Vía aérea principal permeable. Engrosamiento de las paredes bronquiales en forma bilateral. Enfisema pulmonar paraseptal y centro lobulillar bilateral. No se observa imágenes de condensación. Opacidad parenquimatosa mal delimitada en el segmento superior del lóbulo inferior derecho, con imágenes de broncograma en su espesor, que mide aproximadamente 25 mm. de diámetro mayor. Presenta algunas opacidades satélites más pequeñas de similares caracteristicas. Algunos nódulos pulmonares sólidos bilaterales de hasta 5 mm. Atelectasias subsegmentarias en el lóbulo medio y língula. No se observa derrame pleural ni neumotórax. Leve engrosamiento pleural nodular con calcificaciones en el aspecto medial del segmento posterior del lóbulo inferior derecho. Grandes vasos mediastínicos de trayecto y calibre conservados, con extensas placas de ateroma calcificadas parietales aórticas y en troncos supra aórticos. Corazón de tamaño normal. Extensas calcificaciones en arterias coronarias. Linfonodos mediastínicos de tamaño conservado. Pequeña hernia hiatal por deslizamiento. Hernia diafragmática posterior derecha con contenido adiposo.

Impresión:
Enfisema pulmonar. Opacidad parenquimatosa focal del lóbulo inferior derecho de naturaleza indeterminada. Indispensable controlar. Pequeños nódulos pulmonares bilaterales de naturaleza indeterminada. Extensa ateromatosis cálcica aórtica, de troncos supra aórticos y de arterias coronarias. Pequeño engrosamiento pleural calcificado derecho, inespecífico.